Informe de TC de tórax

Hallazgos:
Árbol traqueo-bronquial principal permeable. Leve engrosamiento de las paredes bronquiales central. Parénquima pulmonar sin imágenes de condensación ni nódulos sospechosos. Pequeño nódulos calcificados benignos. Superficie pleural y pericardio sin alteraciones. Corazón de tamaño normal. Calcificaciones coronarias. Grandes vasos mediastínicos sin alteraciones. Engrosamiento asimétrico de la pared esofágica en el tercio medio, en una extensión craneocaudal de aproximadamente 14 cm, de es de aproximadamente el nivel del origen de los troncos supraaórticos hasta la altura de la vena pulmonar inferior derecha. Este engrosamiento contacta la porción posterolateral izquierda de la tráquea sin un claro plano de clivaje con esta estructura determina estenosis del lumen, con dilatación leve proximal. Adenopatías paratraqueales superiores e inferiores derechas, la mayor de 18 mm. Algunos linfonodos periesofágicos de hasta 13 mm. No se aprecia lesiones óseas traumáticas ni destructivas. Pequeña hernia hiatal por deslizamiento

Impresión diagnóstica:
Engrosamiento parietal del tercio medio del esófago de aspecto neoplásico, asociado a adenopatías paratraqueales derechas y periesofágicas. Ateromatosis coronaria. Hernia hiatal.